Tomografía computada de tórax
Hallazgos: Vía aérea principal permeable. Estabilidad de la opacidad nodular subsólida de 3 mm en el segmento apical del LSD (imagen 69) y del nódulo sólido de 5 mm subpleural del segmento lingular inferior (imagen 232). No han aparecido nuevos nódulos pulmonares. No se observa imágenes de condensación. Superficies pleurales y pericardio sin alteraciones. Corazón de tamaño normal. Grandes vasos mediastínicos permeables, de calibre normal. Persisten sin cambios la adenopatía paracardíaca derecha de 6 mm y el linfonodo de la cadena mamaria interna derecha de 4 mm. No se identifica otros linfonodos aumentados de tamaño. Esqueleto torácico sin lesiones destructivas. Reservorio de quimioterapia en región pectoral derecha, con extremo distal de su catéter en vena cava superior.
Impresión: Nódulos pulmonares estables. Adenopatía paracardíaca derecha, sin cambios. Resto del estudio sin nuevos hallazgos..